Tomografía computada de tórax

Hallazgos:
Tráquea y grandes bronquios permeables, de calibre de lo normal, sin adenopatías. Parénquima pulmonar de volumen y arquitectura conservados, mínimo enfisema. Atelectasia subsegmentaria basal. No observo nódulos pulmonares mayor de 6 mm. Las superficies pleurales, y el pericardio no muestran alteraciones. Calcificación leve de la aorta torácica. No hay adenopatías mediastínicas.

Impresión:
Mínimo enfisema. Leve ateromatosis aórtica.